Hallazgos: Leve dilatación de aorta ascendente de 41 mm, sin cambios. En la aorta descendente torácica se identifica una imagen parietal en semiluna en su aspecto posterolateral izquierdo, espontáneamente densa en la fase sin contraste, que se extiende distal a la emergencia de la arteria subclavia izquierda hacia caudal, hasta la emergencia de arterias renales, sin cambios significativos respecto al estudio previo. No se identifican signos de rotura. Placas de ateroma calcificadas aórtica, en válvula aórtica y coronarias. Tronco de la arteria pulmonar de 27 mm de diámetro. Corazón de tamaño limite alto. Pericardio sin alteraciones. No se identifica linfonodos mediastinitos aumentados de tamaño. Árbol traqueo-bronquial principal permeable. Pulmones regularmente insuflados, sin focos de condensación ni nódulos mayores a 5 mm. Quistes pulmonares asilados bilaterales, el mayor de 16 mm en el segmento basal anteromedial del LII, sin cambios. Leve derrame pleural bilateral, mayor a izquierda, asociado a atelectasia pasiva parcial de los lóbulos inferiores. Cambios degenerativos multisegmentarios del esqueleto torácico. Fracturas por aplastamiento sin cambios.
Impresión: Hallazgos compatibles con hematoma intramural en la aorta torácica descendente, tipo B de Stanford, sin signos de rotura. Leve derrame pleural bilateral, mayor a izquierda, asociado a atelectasia pasiva parcial de los lóbulos inferiores. Leve dilatación de la aorta torácica ascendente, sin cambios.